Tomografía computada de tórax
Descripción de hallazgos: Árbol tráqueo-bronquial principal permeable. Grandes vasos mediastínicos de trayecto y calibre normal, con placas calcicas parietales en aorta y vasos supra aorticos. Aorta alongada y tortuosa. Nódulo de 4 mm. en el segmento anterior del lóbulo superior izquierdo. Nódulo de 4,5 mm. en el segmento lingular del lóbulo superior izquierdo. Nódulo de 10 mm. en el segmento basal posterior del lóbulo inferior izquierdo No se observa derrame pleural. No se observa linfonodos mediastínicos aumentados de tamaño. Corazón de tamaño normal.
Impresión: Nódulos pulmonares izquierdos, de naturaleza indeterminada. Ateromatosis calcica aortica y de vasos supra aorticos.